ANTECEDENTES CLINICOS: Obs neumonia por P. jiroveci Enfermedad pulmonar difusa, caracterizada por aumento de atenuación en vidrio esmerilado, con algunas zonas más confluentes en el segmento anterior del lóbulo superior izquierdo y algunas bandas atelectásicas en el lóbulo inferior izquierdo. No se observan quistes pulmonares. No se observa derrame pleural. El árbol traqueo bronquial principal se observa permeable. Las estructuras vasculares mediastínicas no presentan alteraciones. No se observan linfonodos mediastínicos aumentados de tamaño.
Impresión: Las alteraciones descritas son compatibles con una neumonia por Pneumocystis jiroveci.